HALLAZGOS:
Traquea y bronquios permeables, de calibre normal. Parénquima pulmonar de estructura conservada. Se observan al menos 7 nódulos pequeños, el mayor de ellos ubicado en el lóbulo inferior derecho de 7 mm. No se observan focos de condensación ni derrame pleural. Grandes vasos mediastínicos de trayecto y calibre conservado. Placas de ateroma calcificadas en la pared aórtica y en arterias coronarias. Corazón de tamaño normal. Pericardio sin alteraciones. Linfonodos hiliares y mediastínicos de tamaño normal. Aumento de tamaño de la glándula tiroides. No se observan lesiones óseas destructivas.

IMPRESIÓN:
Pequeños nódulos pulmonares de naturaleza indeterminada. Ateroesclerosis aórtica. Bocio.